Informe de TC de tórax
Hallazgos: Árbol traqueo bronquial principal permeable. Grandes vasos mediastínicos de trayecto y calibre normal. Pulmones bien insuflados, sin focos de condensación. Nódulos pulmonares algunos con atenuación en vidrio esmerilado, el mayor de ellos en el segmento posterior del lóbulo inferior derecho de 7 mm, todos sin cambios respecto a exámenes previos. No han aparecido nuevos nódulos pulmonares. No se observan linfonodos mediastínicos aumentados de tamaño. No se observa derrame pleural ni neumotórax. Corazón de tamaño normal. No se observa derrame pericárdico.
Impresión: Control de nódulos pulmones con características de benignidad (estables en tamaño en cuatro años de seguimiento)